TOMOGRAFÍA COMPUTADA DE TÓRAX
DESCRIPCIÓN DE HALLAZGOS: Tráquea y bronquios principales permeables. Opacidades en vidrio esmerilado bilaterales de distribución peribroncovascular y algunas periféricas, mayor a derecha. Condensación en el lóbulo superior derecho. Nódulo pulmonar solido de 4mm en segmento língula (imagen 151). Atelectasias pasivas en ambas bases pulmonares, mayor a derecha. Moderado derrame pleural bilateral, mayor a derecha. No se observan engrosamientos nodulares de la pleura. Catéter de drenaje pleural en el lado izquierdo. Leve derrame pericárdico Grandes vasos mediastínicos de calibre y trayecto normal. Corazón de tamaño normal. No se observa linfonodos aumentados de tamaño. Pequeña hernia hiatal con contenido líquido. En cuerpo vertebral T7 se observa lesión sugerente de hamartoma y algún grado de aplastamiento vertebral. Cambios degenerativos en columna dorsal. Nódulo tiroideo derecho de 10 mm. Catéter venoso subclavio izquierdo con extremo distal en vena cava superior. Edema de pared torácica.
IMPRESIÓN: Moderado derrame pleural bilateral. Focos de vidrio esmerilado y condensación que pueden estar en contexto inflamatorio - Infeccioso.